Informe de TC de tórax

Hallazgos:
Vía aérea principal permeable. Enfisema paraseptal y centroacinar leve. No se observa imágenes de condensación ni nódulos sospechosos. Opacidad en vidrio esmerilado de 7 mm en el segmento anterior del lóbulo superior derecho, inespecífica. Atelectasia subtotal de lóbulos inferiores, mayor a izquierda. Moderado derrame pleural bilateral, no complicado. Corazón de tamaño normal. Leve a moderado derrame pericárdico. Grandes vasos mediastínicos de calibre normal. Defecto de llene lineal excéntrico en la vena yugular interna izquierda no obstructivo. No se observa linfonodos mediastínicos aumento de tamaño. No se identifica lesiones óseas destructivas. Fracturas bilaterales de arcos costales, mayores a izquierda y del tercio medio del cuerpo esternal, con algunos fenómenos reparativos. Catéteres venosos centrales bilaterales (2), uno con su extremo distal en confluencia de venas braquiocefálica e innominada y el otro en vena cava superior. Sonda enteral con extremo distal infradiafragmático.

Impresión diagnóstica:
Enfisema pulmonar. Atelectasia de lóbulos inferiores. Moderado derrame pleural bilateral. Fragmento de trombo residual en vena yugular interna izquierda. Fracturas bilaterales de arcos costales y del cuerpo esternal.